Tomografía computada de tórax
Hallazgos: Árbol tráqueo-bronquial principal permeable. Grandes vasos mediastínicos de trayecto y calibre normal. Atelectasia pasiva de los segmentos basales posterior y lateral del lóbulo inferior izquierdo. Resto de segmentos pulmonares bien insuflados, sin imágenes de condensación ni nódulos. Derrame pleural izquierdo de moderada cuantía. Adenopatia subcarinal de 13 mm en el eje menor. Adenopatia de 7 mm en cadena mamaria interna izquierda. Adenopatías paracardiacas, la mayor a derecha de 10 mm. Corazón de tamaño normal.
Impresión: Derrame pleural izquierdo de moderada cuantía asociado a atelectasia segmentaria basal del lóbulo inferior. Adenopatias mediastinicas.